HALLAZGOS:
Árbol tráqueo-bronquial principal permeable. Grandes vasos mediastínicos de trayecto y calibre normal. Pulmones bien insuflados, sin imágenes de condensación. No se observa nodulos pulmonares sospechosos. No se observa derrame pleural. Linfonodos mediastínicos paraaorticos de 7 mm en su eje menor. Corazón de tamaño normal. Placa de ateroma calcificada a nivel del arco aortico.

IMPRESIÓN DIAGNÓSTICA:
Sin evidencias de diseminación intratoracica de su enfermedad de base.